Tomografía computada de tórax
Descripción de hallazgos: Árbol traqueo-bronquial principal permeable. Pulmones adecuadamente insuflados, sin imágenes de condensación. Atelectasias subsegmentarias bibasales y en língula. Nódulo sólido de 2 mm en el segmento lateral del lóbulo medio. Dos nódulos sólidos de 3 mm en el segmento posterior del lóbulo inferior derecho. Nódulo sólido de 3 mm en el segmento superior del lóbulo inferior derecho. Superficies pleurales y pericardio sin alteraciones. Corazón de tamaño normal. Grandes vasos mediastínicos de trayecto y calibre normales. No se observan linfonodos mediastínicos aumentados de tamaño. Esqueleto torácico sin lesiones. Hígado disminuido de densidad. Presenta una lesión hipodensa de 13 mm en el segmento V. Aerobilia. .
Impresión: Atelectasias subsegmentarias bibasales y en língula. Nódulos pulmonares sólidos, de carácter indeterminado. Esteatosis hepática. Lesión hipodensa hepática, indeterminada. Aerobilia.